TC de tórax
Antecedentes clínicos: Ca operado. Se dispone de examen previo 25/1/16.
Descripción de hallazgos: Árbol tráqueo-bronquial principal permeable. Parénquima pulmonar sin imágenes de condensación ni nódulos pulmonares. Signos de segmentectomía en el lóbulo inferior izquierdo, asociado a bandas atelectásicas cicatriciales sin cambios significativos. Pleura y pericardio sin alteraciones. Corazón de tamaño normal. Grandes vasos mediastínicos de trayecto y calibre normal. aorta infradiafragmática con calcificacion parietal. No se identifica linfonodos mediastínicos aumentados de tamaño. Nódulo tiroideo hipodenso derecho, sin cambios significativos. Cambios degenerativos multisegmentarios de columna dorsal. Focos escleróticos en esqueleto torácico y en articulaciones glenohumerales, sin cambios significativos.
Impresión: Examen sin cambios significativos.